Hallazgos:
Tráquea y bronquios principales permeables. Pulmones bien insuflados, sin condensación, derrame pleural ni neumotórax. Tenues opacidades en vidrio esmerilado en parche difusas y bilaterales, ya presentes en estudio previo. No se observa linfonodos mediastínicos mayores de 10 mm. Grandes vasos mediastínicos de trayecto y calibre normal. Ateromatosis calcificada en aorta y vasos supraaórticos. Corazón de tamaño normal. Sin derrame pericárdico. Nódulo tiroídeo en lóbulo izquierdo de 16 x 12 mm. Hernia hiatal por deslizamiento. Cambios degenerativos de columna vertebral. HALLAZGOS: Estudio sin evidencia de diseminación. Opacidades en vidrio esmerilado difusas, inespecíficas. Nódulo tiroideo en lóbulo izquierdo, se sugiere ecografía tiroídea para mayor caracterización. Ateromatosis aórtica. Hernia hiatal por deslizamiento.